TC DE TÓRAX
HALLAZGOS: Se obtuvo buena representación del tronco y las ramas de la arteria pulmonar. No se observan defectos de llenado sugerentes de trombos. Calibre del tronco de la arteria pulmonar dentro de límites normales. La relación entre el diámetro del ventrículo derecho y el ventrículo izquierdo es menor a 1. Corazón aumentado de tamaño. Moderada cantidad de derrame pericardico, que alcanza los 12 mm de espesor, observando realce de las hojas pericárdicas. Leve a moderada cantidad de derrame pleural bilateral, asociado a condensaciones atelectásicas bi basales. A nivel del parénquima pulmonar no observo focos de condensación. Nódulos en ambos segmentos anteriores de segmentos superiores de 4 mm, inespecíficos.Opacidades de aspecto secuelar, fibroretráctiles en vértice pulmonar derecho. Linfonodos pre carinales de hasta 13 mm.
IMPRESIÓN: Examen negativo para TEP. Moderado derrame pericardico, con características sugerentes de pericarditis. Leve derrame pleural bilateral. Linfoadenopatías mediastínicas. Nódulos pulmonares de aspecto inespecífico.